TC de tórax
Hallazgos: Árbol traqueo bronquial principal permeable. Parénquima pulmonar sin imágenes de condensación ni nódulos mayores de 3 mm. Foco de enfisema y quistes enfisematosos distribuidos en forma bilateral. Corazón de tamaño normal. No se observa derrame pericárdico. Grandes vasos mediastínicos de trayecto y calibre normales. Aterosclerosis aórtica. No se observa linfonodos mediastínicos aumentados de tamaño. Algunos linfonodos paratraqueales derechos inferiores calcificados. No se observa derrame pleural,. Esqueleto torácico sin lesiones destructivas.
Impresión: Enfisema pulmonar.